Informe de TC de tórax
Hallazgos: Examen técnicamente adecuado, con buena opacificación de la arteria pulmonar y sus ramas. No se observan defectos de llene en el árbol arterial pulmonar compatibles con trombos. Tronco de la arteria pulmonar de 28 mm de diámetro. Corazón aumentado de tamaño, con relación VD/VI < 1. Pequeña cantidad de líquido pericárdico. Grandes vasos mediastínicos de calibre y trayecto conservados. Vena hemiácigos accesoria. No se observan linfonodos mediastínicos mayores de 10 mm. Moderado derrame pleural derecho y leve izquierdo. Tráquea y bronquios principales permeables. Engrosamiento septal liso y de las cisuras, asociado a vidrio esmerilado difuso bilateral de predominio central. También se aprecian pequeños focos de relleno alveolar periféricos en segmentos superior del lóbulo inferior izquierdo y basales de ambos lóbulos inferiores. Atelectasias subsegmentarias bibasales. Esqueleto torácico sin lesiones infiltrativas ni destructivas evidentes. Reflujo del medio contraste hacia las venas hepáticas y algunos signos de daño hepático crónico.
Impresión diagnóstica: Examen sin evidencia de tromboembolismo pulmonar. Signos de edema pulmonar agudo. Los pequeños focos de relleno alveolar periféricos pueden estar en contexto de congestión pulmonar o bien por un proceso inflamatorio infeccioso sobreagregado. Derrame pleural bilateral moderado a derecha y leve a izquierda. Cardiomegalia.